Hallazgos:
Árbol tráqueo bronquial principal permeable y de calibre normal. Corazón de tamaño normal. No se observa derrame pericárdico. Aorta y ramas supra aórticas principales de calibre normal. Ateromatosis cálcica de la aorta. Adenopatías mediastínica para traqueales subcarinales, varias parcialmente calcificadas, que miden hasta 17 mm de diámetro menor. Se identifican bronquiectasias de distribución difusa, algunas con tapones mucosos, asociado a múltiples nódulos centrilobulillares con morfología de arbol en brote. Nódulo calcificado de 13 mm en el segmento superior del lóbulo inferior derecho. No se identifica derrame pleural ni neumótorax. Lesiónes quísticas hepáticas de hasta 17 mm.

Impresión:
Bronquiectasias bilaterales y signos de enfermedad de la vía aérea pequeña, sin elementos de firbosis. Adenopatías mediastínicas. Nódulo calcificado en el lóbulo inferior derecho. Quistes hepáticos.